Hallazgos:
Se obtuvo representación adecuada tanto del territorio de la aorta como de la arteria pulmonar, demostrando que la aorta torácica es de calibre normal (segmento ascendente 2,9 cm, segmento descendente 2,4 cm), sin dilataciones ni estenosis. Existe un leve engrosamiento parietal del segmento descendente y abdominal, que no realza significativamente tras administrar contraste, y resulta sugerente de cambios ateromatosos iniciales. Troncos supraaórticos de calibre normal, sin estenosis ni alteraciones parietales. Ramas principales intraabdominales (tronco celiaco, arteria mesentérica superior y arterias renales) permeables. La arteria mesentérica inferior presenta una estenosis crítica-oclusion en su origen, con buen llene hacia distal por colaterales. Arteria pulmonar de calibre normal, permeable. Corazón de tamaño normal, mínimo engrosamiento pericárdico. El parenquimograma del hígado y el bazo es normal, se advierte una lesión focal hepática que compromete los segmentos VI y VII, y presenta llene nodular centrípeto tras la inyección de medio de contraste endovenoso, que mide 6 cm compatible con hemangioma. Otras lesiones hipodensas sin realce, sugerentes de quistes en ambos lóbulos. Riñones de tamaño normal, sin lesiones. Vena cava inferior de calibre normal. No observo alteraciones de asas intestinales. No observo líquido libre. Tráquea y bronquios principales permeables. Moderado enfisema pulmonar de distribución preferente centro-acinar y en lóbulos superiores.

Impresión diagnóstica:
Mínimo engrosamiento parietal de la aorta descendente que impresiona en el contexto de incipientes cambios ateromatosos, no se demostró evidencia categórica de vasculitis. Estenosis del origen de la arteria mesentérica inferior, con flujo colateral a distal. Lesión focal hepática compatible con hemangioma. Moderado enfisema pulmonar.